TOMOGRAFÍA COMPUTADA DE TÓRAX

DESCRIPCIÓN DE HALLAZGOS:
Adecuada opacificación del tronco de la arteria pulmonra, que es de calibre normal (20 mm) y permeable, al igual que sus ramas principales y segmentarias. Corazón de tamaño normal. Relación VD/VI menor a 1. Grandes vasos mediastínicos de trayecto y calibre normal. La arteria carótida común derecha disminuida de calibre. Ateromatosis cálcica de la aorta, anillo valvular mitral y coronarias. Se observan linfonodos hiliares derechos de hasta 12 mm (con calcificación central) y mediastínicos menores a 10 mm en ventana aortopulmonar, subcarinales y paratraqueal izquierda. Hernia hiatal con un segmento del fondo gástrico en el tórax. Árbol tráqueo-bronquial principal permeable. Se aprecian calcificaciones de las paredes bronquiales. Opacidades lineales en ambos lóbulos superiores, de aspecto secuelar. Nódulo pulmonar de 3 mm en el segmento posterior del lóbulo superior derecho. Nódulo pulmonar de 3 mm en el segmento anterior del lóbulo superior izquierdo. No se observa derrame pleural.

IMPRESIÓN:
Examen negativo para TEP. Pequeños nódulos pulmonares de naturaleza indeterminada. Ateromatosis cálcica de la aorta, anillo valvular mitral y coronarias. Hernia hiatal.